HALLAZGOS: Defecto de llene neto en rama segmentaria basal ántero-medial izquierda de la arteria pulmonar , compatible con trombo. Área de menor captación del contraste en pulmón atelectásico en la base derecha, que probablemente representa tromboembolismo subsegmentario. Opacidades en vidrio esmerilado bilaterales de predominio en las bases. Nódulos cisurales a derecha de hasta 5 mm. Árbol tráqueo-bronquial principal permeable, tubo traqueal bien posicionado, escasas secreciones que ocupan parcialmente la luz de la tráquea distal. Atelectasia pasiva parcial de segmentos basales de ambos lóbulos inferiores, en relación a moderado derrame pleural bilateral, mayor a derecha, sin imagen de encapsulamiento. No se observa derrame pericárdico. Corazón de tamaño normal, con relación VD/VI menor a uno. Grandes vasos mediastínicos de trayecto y calibre normales. Catéter subclavio derecho con su extremo en la aurícula derecha. Esófago torácico moderadamente distendido con contenido líquido, y con aparente engrosamiento difuso de su pared. Sonda enteral con extremo distal dirigido hacia abdomen. Hernia hiatal. No se observan linfonodos mediastínicos aumentados de tamaño.
IMPRESIÓN: Hallazgos compatibles con tromboembolismo pulmonar de aspecto agudo derrame a nivel segmentario, sin evidencia de sobrecarga del VD. Opacidades parenquimatosas pulmonares en vidrio esmerilado parcheadas, probablemente de naturaleza inflamatorio - Infecciosa. Moderado derrame pleural bilateral.